TC de tórax

Descripción de hallazgos:
Vía aérea principal permeable. Persiste el engrosamiento bronquial difuso bilateral, sin cambios significativos. Compromiso intersticial bilateral caracterizado por opacidades reticulares periféricas asociadas a bronquiectasias por tracción, de predominio basal, de similar extensión que en estudio previo. Tenue vidrio esmerilado periférico en los segmentos posteriores de ambos campos pulmonares, de leve predominio a derecha, incluso podría ser hipo ventilatorio. Atelectasias subsegmentarias bibasales. No se observa focos de condensación. Ha aparecido leve derrame pleural bilateral, mayor a derecha. Cardiomegalia a expensas de crecimiento de las cavidades derechas. No se observa derrame pericárdico. Tronco de arteria pulmonar de 29 mm de diámetro. Marcapasos-desfibrilador subcutáneo en el hemitórax superior izquierdo, con extremo distales de los electrodos situados en la aurícula derecha, ventrículo derecho y seno coronario. Cambios post cirugía de revascularización miocárdica. Restantes grandes vasos mediastínicos presentan calibre conservado. Ateromatosis calcificada aórtica y de vasos supraaórticos. Se mantiene sin variaciones significativas la lesión mediastínica paratraqueal derecha de 57 x 38 mm, de contornos bien delimitados. Linfonodo paraaórtico izquierdo prominente, de leve mayor tamaño que en estudio previo, actualmente mide 9 mm de diámetro menor. Adenopatías paratraqueales inferiores izquierdas y subcarinales de hasta 15 mm de diámetro menor por Esqueleto torácico sin evidencia de lesiones infiltrativas. Leves cambios degenerativos multisegmentarios de la columna dorsal. Suturas metálicas esternales continuas. Las imágenes de la mama superior muestra leve ascitis perihepática y periesplénica, además de edema de la pared de vesícula biliar la que muestra cálculo en su interior.

Impresión diagnóstica:
Enfermedad pulmonar intersticial difusa fibrosa, con patrón de posible UIP, morfológicamente estable. Leve derrame pleural bilateral, leve ascitis y adenopatías mediastínicas no evidentes en estudio previo, pueden reflejar congestión pulmonar. Lesión mediastínica delimitada paratraqueal superior derecha, sin variaciones significativas. Cardiomegalia, signos de sobrecarga del VD. Ateromatosis calcificada aórtica y de vasos supraaórticos. Colelitiasis.